Tomografía computada de tórax

Descripción de hallazgos:
Tráquea y bronquios principales permeables y de calibre conservado Aumento de tamaño del corazón, dependiente principalmente de las cavidades cardíacas derecha y en especial de la aurícula, con reflujo de medio de contraste hacia las venas suprahepáticas. Aumento de calibre de la arteria pulmonar, con un diámetro del tronco de 3.5 cm. En el territorio vascular pulmonar no se observan defectos de llene ni deformaciones de la pared arterial que sugieren un tromboembolismo. Linfonodos hiliares y mediastínicos de tamaño normal. En el parénquima se observa aumento de densidad en vidrio esmerilado, con patrón en mosaico, que tiene el aspecto de redistribución vascular, como se observa en casos de hipertensión pulmonar. Aspecto heterogéneo del parénquima hepático y moderada hepatomegalia por congestión venosa.

Impresión diagnóstica:
Signos de hipertensión pulmonar y sobrecarga de las cavidades cardiacas derechas. No se observaron signos de tromboembolismo.